Descripción de hallazgos:
Árbol traqueo bronquial principal permeable. La opacidad del vértice pulmonar izquierdo corresponde a una exostosis de la primera costilla, de aspecto no agresivo. Nódulos no calcificados de diámetros inferiores a 3 mm en segmento anterior del lóbulo superior derecho (2), segmento lateral del lóbulo medio y segmento basal lateral del lóbulo inferior izquierdo. Nódulo en contacto con la superficie pleural, de 6.6 mm en segmento basal antero medial del lóbulo inferior izquierdo. Aorta, arteria pulmonar de calibre normal, finas calcificaciones del arco aórtico. No observo adenopatías mediastínicas. No hay derrame pleural ni pericárdico. En los cortes que incluyen abdomen se ve litiasis vesicular.

Impresión diagnóstica:
Imagen nodular del vértice izquierdo corresponde a imagen ósea sobreproyectada. Pequeños nódulos pulmonares, la mayoría de aspecto benigno, se sugiere controlar con tomografía computada no contrastada en seis meses. Colelitiasis.